HALLAZGOS: Árbol tráqueo-bronquial principal permeable. Grandes vasos mediastínicos de trayecto y calibre normal. Pulmones bien insuflados, sin sombras de condensación. Nódulo de 4 mm de diámetro en el segmento apical del lobulo superior derecho. Nódulos de 4 y 7 mm de diámetro en el segmento superior del lobulo inferior izquierdo, adyacentes a la cisura pleural. No se observa derrame pleural. No se observa linfonodos mediastínicos aumentados de tamaño. Corazón de tamaño normal.
IMPRESIÓN DIAGNÓSTICA: Pequeños nódulos pulmonares de naturaleza indeterminada.